INFORME DE TC DE TÓRAX

HALLAZGOS:
Examen técnicamente adecuado con buena opacificación del tronco arterial pulmonar y sus ramas. No se observa afectación de llene sugerentes de trombos. Tronco arteria pulmonar en de calibre normal, mide 23 mm. Grandes vasos mediastínicos de trayecto calibre normales. Corazón de tamaño normal, con relación VD/VI menor a 1. No se observa derrame pericárdico. No se observan adenopatías mediastínicas, hiliares ni axilares. Vía aérea central permeable. Leve engrosamiento las paredes bronquiales. Engrosamiento septal liso en ambos lóbulos superiores, y en menor grado en lóbulos inferiores. Pequeños nódulos centrolobulillares en vidrio esmerilado en todos los segmentos pulmonares, de predominio basal derecho. Pequeño foco parchado en vidrio esmerilado en el segmento apicoposterior del lóbulo superior izquierdo. Leve a moderado derrame pleural bilateral. Atelectasias subsegmentarias bibasales. No se observa lesiones óseas traumáticas ni destructivas.

IMPRESIÓN DIAGNÓSTICA:
Estudio negativo para tromboembolismo pulmonar. Congestión pulmonar que asociada a leve a moderado derrame pleural bilateral. Nódulos de distribución centrolobulillar, que si bien pueden estar en contexto de la congestión, no permiten descartar un componente inflamatorio - infeccioso sobreagregado.